HALLAZGOS: Árbol traqueo-bronquial principal permeable, con opacidades en paredes traqueales, sugerentes de secreciones. Engrosamiento de las paredes bronquiales. Cambios postquirúrgicos hiliar derecho y signos de lobectomía superior derecha. Sin imágenes de condensación ni nódulos sospechosos. Enfisema paraseptal y centrolobulillar severo. Superficies pleurales y pericardio sin alteraciones. Corazón de tamaño normal. Calcificación de arterias coronarias. Aorta de calibre y trayecto normal. Calcificaciones ateromatosas aórticas y de troncos supraaórticos Linfonodos mediastínicos de tamaño normal. No se observa adenopatías hiliares. Fractura consolidada del 5º arco costal posterior derecho. Sin evidencia de lesiones infiltrativas. Material de osteosíntesis en columna lumbar. Hernia diafragmática posterior izquierda. Pequeño nódulo hipodenso tiroideo derecho.
IMPRESIÓN: Enfisema pulmonar. Ateromatosis aórtica y coronaria.